Hallazgos: TET a 27 mm de la carina. Árbol tráqueo-bronquial principal permeable. Secreciones ocupando parcialmente lumen de bronquio izquierdo. Sonda enteral en esófago y su extremo distal a nivel abdominal. CVC ingresando en la vena yugular izquierda y su extremo distal se observa a nivel distal de la vena innominada. Examen limitado por artefacto de movimiento. Grandes vasos mediastínicos de trayecto y calibre normal. Ascenso diafragmático izquierdo. Engrosamiento cisural bilateral. Focos de condensación con broncograma aéreo en los segmentos basales de ambos lóbulos inferiores. Opacidad en vidrio esmerilado que predomina en lóbulos inferiores. Derrame pleural bilateral moderado. Linfonodos mediastínicos aumentados de tamaño a nivel paratraqueal inferior y prevascular, de hasta 12 mm. Corazón de tamaño normal. Edema difuso del tejido adiposo mediastinico y subcutaneo.
Impresión diagnóstica: Patrón de relleno alveolar parcial pulmonar, puede corresponder a edema o ser se origen infeccioso. Adenopatías mediastínicas.